TOMOGRAFÍA COMPUTADA DE TÓRAX

HALLAZGOS:
Árbol traqueo-bronquial principal permeable. No se observa foco de condensación ni nódulos sospechosos. Nódulo calcificado de 7 mm en lóbulo inferior derecho, benigno. Bandas parenquimatosas bibasales atelectásicas, de predominio en lóbulo medio y segmento lingular. Quistes pulmonares aislados bilaterales de pared fina, de hasta 7 mm. No se observa derrame pleural ni pericárdico. Corazón de tamaño normal. Grandes vasos mediastínicos de trayecto y calibre conservados. No se observan linfonodos mediastínicos mayores de 10 mm. Linfonodo hiliar izquierdo calcificado. Pequeña hernia hiatal por deslizamiento. En el esqueleto torácico no se observan lesiones óseas destructivas. Cuerpo extraño metálico en el plano subcutáneo profundo de la región pectoral izquierda, de 3 mm. Glándula tiroides disminuida de tamaño. Hernias diafragmáticas posteriores con contenido adiposo, sin signos de complicación.

IMPRESIÓN:
Hernia hiatal.